Hallazgos:
Tráquea y bronquios permeables, de calibre normal. Enfisema centro lobulillar mayor en los lóbulos superiores. Nódulo de 3 mm en el segmento posterior del lóbulo superior derecho. Opacidad hipoventilatoria basales posteriores bilaterales. Superficies pleurales normales. Grandes vasos de trayecto y calibre conservado. Placa de ateroma calcificada en la pared aórtica, tronco supra aórtico y arterias coronarias. Corazón de tamaño normal. Linfonodos mediastínicos normales. No se observa lesiones óseas.

Impresión diagnóstica:
Enfisema pulmonar. Ateroesclerosis aórtica y de arterias coronarias.